Informe de TC de tórax
Descripción de hallazgos: Vía aérea principal permeable. Extenso foco de relleno alveolar de prácticamente todo el lóbulo superior izquierdo, con broncograma aéreo, y de segmentos basales del lóbulo inferior del mismo lado. Nódulo espiculado de 40 mm en segmento anterior del lóbulo superior derecho, cavitado. Se observa otro nódulo de similares características en el segmento apical del lóbulo inferior del mismo lado, de 33 mm de diámetro. Atelectasias subsegmentarias en el lóbulo superior derecho. Pericardio sin alteraciones. Leve derrame pleural izquierdo. No se observan defectos de llene en el árbol arterial pulmonar compatibles con trombos. Cámaras cardiacas de tamaño conservado, con relación VD/VI < 1. Principales vasos mediastínicos de trayecto normal.Tronco de la arteria pulmonar de 32 mm de diámetro. Nódulo tiroideo izquierdo de 28 mm de diámetro. Suturas esternotomía continuas, bien alineadas. No se observa otras lesiones óseas traumáticas ni destructivas en el esqueleto visualizado.
Impresión: Examen sin evidencias de tromboembolismo pulmonar. Extenso foco de condensación que compromete el lóbulo superior izquierdo casi en su totalidad y otros focos de relleno alveolar en segmentos basales del lóbulo inferior ipsilateral. Derrame pleural izquierdo. Nódulos pulmonares derechos, cavitados, sugerentes de metástasis. Nódulo tiroideo izquierdo. Aumento del calibre del tronco de la arteria pulmonar, que puede estar en contexto de hipertensión pulmonar.